Informe de TC de tórax
Hallazgos: Moderada cuantía de secreciones traqueales distales y en bronquios fuentes. Tubo traqueal con extremo distal a 16 mm de la carina. Engrosamiento de las paredes bronquiales. Atelectasia completa del lóbulo medio y lóbulo inferior derecho. Atelectasia parcial del lóbulo inferior izquierdo. No se observan nódulos sospechosos en el parénquima evaluable. Pequeños nódulos calcificados bilaterales, benignos. Moderado derrame pleural derecho, de mayor cuantía y aparición de leve derrame pleural izquierdo. Adenopatías cervicales bajas derechas de hasta 20 mm, paratraqueales superiores derechas de hasta 23 mm e inferiores de hasta 22 mm, subcarinales de hasta 11 mm, periesofágica de 15 mm, hiliares derechas de hasta 17 mm, y epipericárdicas bilaterales de hasta 13 mm. Corazón de tamaño normal. Calcificaciones coronarias. Pericardio fino. Grandes vasos mediastínicos de trayecto y calibre normal. Placas de ateroma cálcicas en la pared de la aorta. Catéter yugular derecho con extremo distal en vena cava superior. Sonda enteral con extremo distal infradiafragmático. No se observa lesiones óseas de aspecto agresivo. Secuela de fractura clavicular y costales izquierda antiguas.
Impresión diagnóstica: Múltiples adenopatías cervicales bajas, mediastínicas e hiliares derechas de aspecto secundario. Moderado derrame pleural derecho de mayor cuantía y aparición de leve derrame pleural izquierdo. Atelectasia completa del lóbulo medio y lóbulo inferior derecho y parcial del lóbulo inferior izquierdo. Ateromatosis aortocoronaria. Tubo traqueal con extremo distal en posición baja.